Hallazgos:
Árbol traqueo-bronquial principal permeable. Pulmones adecuadamente insuflados, no se observa focos de condensación. Patrón micronodular pulmonar bilateral que compromete los lóbulos superiores y, en menor medida, las regiones medias, con distribución centrolobulillar y otros en relación a las cisuras y los ejes broncovasculares. Corazón de tamaño normal. Grandes vasos mediastínicos de calibre y trayecto conservados. Linfonodos mediastínicos menores a 10 mm de diámetro, algunos calcificados. Esqueleto torácico sin lesiones infiltrativas ni traumáticas evidentes.

Impresión diagnóstica:
Hallazgos compatibles con silicosis simple.